Informe de TC de tórax

Descripción de hallazgos:
Vía aérea principal permeable, con tubo traqueal a 45 mm de carina. Secreciones en bronquio fuente izquierdo. Aumento del derrame pleural bilateral, mayor a derecha, siendo moderado, asociado a atelectasia de gran parte de los lóbulos inferiores. Retiro del drenaje derecho. Disminución de los signos de edema intersticial, persistiendo leve vidrio esmerilado perihiliar. No se identifica focos de condensación ni neumotórax. Prácticamente ha desaparecido la opacidad nodular apical del lóbulo superior derecho. Grandes vasos mediastínicos permeables y de calibre conservado. Ateromatosis aórtica. Corazón aumentado de tamaño, con crecimiento de la aurícula izquierda. No se observa derrame pericárdico. Linfonodos mediastínicos menores de 10 mm Sonda enteral avanzada a abdomen. Catéter central derecho con extremo distal insinuado en la vena cava superior. No se observa lesiones óseas destructivas.

Impresión diagnóstica:
Aumento del derrame pleural bilateral, moderado, mayor a derecha. Resolución de la opacidad nodular del lóbulo superior derecho. Cardiomegalia. Ateromatosis aórtica.